TC de tórax

Descripción de hallazgos:
Tráquea y bronquios principales permeables, de calibre conservado. Pulmones adecuadamente insuflados, no se observan nódulos ni imágenes de condensación. Grandes vasos mediastínicos de calibre conservado. La arteria pulmonar mide 28 mm., la aorta ascendente 26 mm. y la aorta descendente 22 mm. Corazón de tamaño normal. Pericardio sin alteraciones. Engrosamiento pleural difuso y regular en hemitórax derecho. No se observa derrame pleural. Linfonodos mediastínicos, hiliares y parietales de tamaño conservado. Estructura ósea conservada. Linfonodos cervicales inferiores levemente aumentados de tamaño. Nódulo cutáneo anterior izquierdo de 12 mm. y nódulo dorsal izquierdo de 6 mm

Impresión:
Linfonodos cervicales inferiores levemente aumentados de tamaño. Nódulos cutáneos izquierdos.